Tomografía computada de tórax
Hallazgos: Artefacto de movimiento respiratorio. Adecuado contraste de arteria pulmonar y ramas segmentarias. No se observan defectos de llene sugerentes de trombos. Arteria pulmonar de calibre normal. Cámaras cardiacas de tamaño conservado, sin desviación de septo y con relación VD/VI menor a 1. Calcificaciones en arterias coronarias. Dilatación de aorta ascendente hasta 42 mm. Algunas placas de ateroma parietales calcificadas en arco y aorta descendente. Aumento de calibre de vena ácigos. No se observa linfonodos mediastínicos aumentados de tamaño. Vía aérea principal permeable. Tenues densidades nodulares centrolobulillares en la periferia de los lóbulos superiores, que pudieran estar en relación con hábito tabáquico. Atelectasia parcial de los lóbulos inferiores y segmento lingular inferior. Leve derrame pleural bilateral mayor a derecha. No se observa neumotórax. Disminución de altura de cuerpos vertebrales dorsales T6, T11 y T12.
Impresión: Examen sin evidencias de tromboembolismo pulmonar. Derrame pleural bilateral leve asociado a atelectasia parcial de los lóbulos inferiores y língula. Dilatación de aorta ascendente. Ateromatosis cálcica aórtica y coronaria.